INFORME DE TC DE TÓRAX

HALLAZGOS:
Árbol tráqueo-bronquial principal permeable. No se observa defectos de llene sugerentes de trombo en el lecho arterial pulmonar hasta ramas segmentarias. Imágenes acinares parcialmente confluentes en el lóbulo superior derecho, asociado a algunas densidades centro-lobulillares con configuración en “árbol en brote” Imágenes similares se observan en el lóbulo medio y lóbulo inferior derecho. Derrame pleural izquierdo de moderada cuantía.

IMPRESIÓN DIAGNÓSTICA:
Las imágenes descritas son compatibles con neumonia multifocal. Derrame pleural izquierdo moderado.